Informe de TC de tórax

Hallazgos:
Tráquea y bronquios principales permeables. Pulmones adecuadamente insuflados. No se observa focos de condensación. Algunas imágenes centrolobulillares mal definidas en vidrio esmerilado en los segmentos basales del lóbulo inferior derecho de significativa menor cuantía en relación a estudio tomográfico previo. Nódulos pulmonares de 2 mm (imagen 58 y 61) en lóbulo superior izquierdo, nódulo de 5 mm en segmento basal posterior del lóbulo inferior derecho (imagen 96) y opacidad nodular de 5 mm en segmento lateral basal del lóbulo inferior izquierdo (imagen 114), todos presentes en TC previa y sin cambios significativos. No han aparecido nuevos nódulos. Pleuras y pericardio normales. Corazón de tamaño normal. Linfonodos mediastínicos e hiliares de tamaño y aspecto normal. Grandes vasos mediastínicos de calibre y trayecto normales. Placas de ateroma calcificadas en aorta. Esqueleto torácico sin lesiones traumáticas ni infiltrativas evidentes. Nódulo tiroídeo derecho hipodenso de 5 mm..

Impresión diagnóstica:
Pequeños nódulos pulmonares bilaterales de naturaleza indeterminada, estables. Ateromatosis aórtica. Nódulo tiroideo derecho.